TC de tórax
Descripción de hallazgos: Examen limitado por artefacto de movimiento. Tubo endotraqueal a 55 mm de la carina. Sonda enteral con extremo distal en bulbo duodenal. Tráquea y bronquios principales permeables, de calibre normal. Se observa múltiples focos de condensación, los de mayor tamaño en segmento posterior del lóbulo superior derecho, lóbulo inferior derecho y segmentos superior, basal posterior y lateral del lóbulo inferior izquierdo, asociado a opacidades nodulares con morfología en árbol en brote difusas de predominio en segmentos posteriores. Además se observan múltiples imágenes quísticas difusas, de pared fina, que miden entre 13 y 2 mm, con predominio del lóbulo medio, que no presentan una evidente comunicación con el árbol bronquial, que impresionan corresponder a lesiones excavadas. No se observa derrame pleural. Adenopatías hiliares bilaterales de aspecto reactivo. Grandes vasos mediastínicos de calibre y trayecto normal. Pequeña placa parietal calcificada en aorta descendente. Corazón de tamaño normal. Cambios degenerativos en columna vertebral.
Impresión diagnóstica: Hallazgos compatibles con neumonía multifocal y con signos de excavación. Dada su ubicación podría estar relacionado con fenómenos de aspiración.